Informe de TC de tórax
Descripción de hallazgos: Vía aérea principal permeable. No se observa focos de condensación. Persiste nódulo pulmonar de 5 mm en segmento anterior del lóbulo superior derecho y algunas opacidades nodulares subpleurales bilaterales de hasta 4 mm en el segmento basal, lateral del lóbulo inferior izquierdo, sin variaciones respecto a estudio previo. Atelectasias subsegmentarias en los lóbulos inferiores. Tronco de la arteria pulmonar mide aproximadamente 30 mm. Aorta de calibre normal y permeable. Corazón de tamaño normal. Linfonodos mediastínicos de tamaño normal.
Impresión diagnóstica: Pequeños nódulos pulmonares bilaterales estables en tamaño.